Descripción de hallazgos: Árbol traqueobronquial principal permeable. No se observan focos de condensación ni nódulos pulmonares sospechosos. Superficies pleurales y pericardio sin alteraciones. Corazón de tamaño normal. Grandes vasos mediastínicos de calibre y trayecto conservados. No identifico adenopatías mediastínicas. Esqueleto torácico sin lesiones agresivas.
Impresión diagnóstica: Estudio sin hallazgos patológicos.